INFORME DE TC DE TÓRAX
HALLAZGOS: Árbol tráqueo-bronquial principal permeable. No se observan focos de condensación. Los nódulos pulmonares bilaterales descritos en estudio previo, no demuestran cambios significativos en su tamaño, de hasta 5 mm. No se identifica aparición de nódulos pulmonares nuevos. Corazón de tamaño conservado. No se identifica derrame pleural. Pericardio sin alteraciones. No se observan linfonodos mediastínicos mayores a 10 mm. No se observan lesiones óseas destructivas ni traumáticas en el esqueleto óseo torácico. Catéter venoso subclavio izquierdo con extremo distal en tronco venoso braquiocefálico. Nódulo tiroideo izquierdo, de 6 mm, sin cambios respecto a estudio previo.
IMPRESIÓN DIAGNÓSTICA: Control de nódulos pulmonares, sin cambios en su tamaño respecto a estudio previo. Nódulo tiroideo sin cambios.